Hallazgos: Árbol tráqueo-bronquial principal permeable. Grandes vasos mediastínicos de calibre normal. Arteria subclavia derecha aberrante. Acentuado compromiso enfisematoso de ambos campos pulmonares, con predominio de los lóbulos superiores. Nodulo de 5 mm en la segmento basal posterior del lobulo inferior derecho. Pequeño foco de opacidades de distribución centrolobulillar peribronquial en el segmento posterior del lóbulo superior derecho. No se observa derrame pleural. No se observa linfonodos mediastínicos aumentados de tamaño. Corazón de tamaño normal.
Impresión diagnóstica: Enfisema pulmonar. Nodulo pulmonar de naturaleza indeterminada. Opacidades de distribucion centrolobulillar peribronquial en el lobulo superior derecha, posiblemente en relación a cuadro infeccioso de la vía aérea periférica